Informe de TC de tórax
Descripción de hallazgos: Examen técnicamente adecuado, con buena opacificación de la arteria pulmonar y sus ramas. En este estudio no se observan defectos de llene en el árbol arterial pulmonar compatibles con trombos. Tronco de la arteria pulmonar de 31 mm de diámetro. Corazón de tamaño aumentado a expensas de aurícula y ventrículo derechos, con una relación VD/VI > 1. Grandes vasos mediastínicos de calibre y trayecto normales, con placas de ateromas en el arco aórtico, en el origen de los vasos supraaórticos y en las arterias coronarias. Linfonodos mediastínicos aumentado de tamaño, de hasta 16 mm en el grupo sub aórtico. Derrame pleural izquierdo laminar. Leve derrame pericárdico. Árbol traqueo-bronquial principal permeable. Extensas opacidades en vidrio esmerilado y focos de relleno alveolar parcialmente confluentes en ambos lóbulos superiores, no visibles en estudio previo. Opacidades en vidrio esmerilado en el lóbulo medio y foco de condensación en los segmentos basales posteriores del lóbulo inferior izquierdo, este último con componente atelectásico, no presenta en el estudio previo. Bronquiolectasias y bronquiectasias en ambos lóbulos superiores, con bandas fibróticas apicales a derecha concordantes con secuelas de TBC. Patrón reticular subpleural con gradiente ápico basal en ambos campos pulmonares, sin identificar panalización. Moderado enfisema paraseptal y centrolobulillar. No se identifican nódulos pulmonares de carácter sospechoso. Marcada osteopenia difusa. Fractura por aplastamiento de las 7ª vértebra torácica, más acentuado en comparación con el estudio previo. Colelitiasis como hallazgo incidental.
Impresión: Examen sin evidencias de tromboembolismo pulmonar. Opacidades en vidrio esmerilado y focos de condensación en ambos lóbulos superiores, lóbulo medio y segmentos basales posteriores del lóbulo inferior izquierdo, compatibles con proceso inflamatorio - Infeccioso en evolución. Cardiomegalia. Signos de sobrecarga ventricular derecha. Derrame pleural izquierdo laminar. Leve derrame pericárdico. Enfisema pulmonar moderado. Ateromatosis aorto-coronaria. Fractura por aplastamiento de la 7ª vértebra torácica con progresión del colapso vertebral.